Informe de TC de tórax

Hallazgos:
Árbol tráqueo-bronquial principal permeable. Pulmones bien insuflados, sin imágenes de condensación Nódulo sólido de 5 mm en segmento basal anterior del lóbulo inferior izquierdo. Granuloma calcificado de 2 mm en segmento basal lateral del lóbulo inferior izquierdo. Nódulo de 2 mm segmento anterior LSD y de 3 mm segmento anterior LSI. No se observa derrame pleural ni neumotórax. No se observan linfonodos mediastínicos aumentados de tamaño. Grandes vasos mediastínicos de trayecto y calibre normal. Corazón de tamaño normal.

Impresión diagnóstica:
Nódulos pulmonares de naturaleza indeterminada.